TC de tórax
Descripción de hallazgos: Artefacto de respiración del apciente Examen técnicamente adecuado, con buena opacificación de la arteria pulmonar y sus ramas. No se observan defectos de llene en el árbol arterial pulmonar compatibles con trombos. Tronco de la arteria pulmonar de 31 mm de diámetro. La aorta ascedente mide 31 mm. Cámaras cardiacas de tamaño aumentado, con relación VD/VI < 1. Grandes vasos mediastínicos sin alteraciones. Placas de ateroma calcificada en cayado aórtico, vasos supraaorticos y coronarios. No se observan linfonodos mediastínicos mayores a 10 mm en su eje menor. Superficies pleurales y pericardio sin alteraciones. Árbol traqueo-bronquial principal permeable. Tubo traqueal con su extremo distal a 28 mm de la carina. Focos de condensación atelectásica en segmento posterior del lóbulo superior derecho, segmento superior del lóbulo inferior derecho, segmento superior del lóbulo inferior izquierdo y un pequeño foco de condensación en el segmento lateral del lóbulo medio. Pequeños quistes de hasta 9 mm en el segmento anterior del lóbulo superior derecho. Esqueleto torácico sin lesiones traumáticas ni infiltrativas evidentes.
Impresión diagnóstica: Examen sin evidencias de tromboembolismo pulmonar. Aumento del diámetro del tronco de la arteria pulmonar, lo que puede estar en contexto de hipertensión pulmonar. Aumento del tamaño cardiaco. Ateromatosis aórtica, de vasos supraaorticos y coronarios. Focos de condensación atelectásica en el aspecto posterior de ambos campos pulmonares